Tomografía computada de tórax
Hallazgos: Árbol tráqueo-bronquial principal permeable. Grandes vasos mediastínicos de trayecto y calibre normal. Pulmones bien insuflados, sin sombras de condensación. En ambos pulmones y de predominio superior existen múltiples opacidades centrolobulillares en vidrio esmerilado, asociado a enfisema centroacinar. En el lóbulo superior izquierdo se observan pequeños focos de densidades centrolobulillares con morfología en arbol en brote. No se observa derrame pleural. Linfonodos mediastínicos normales. Corazón de tamaño normal.
Impresión: Enfisema pulmonar Signos compatibles con enfermedad pulmonar asociada a tabaco (RB-ILD). Los focos de densidades en arbol en brote pueden corresponder a un cuadro infeccioso intercurrente.